Informe de TC de tórax

Hallazgos:
Árbol traqueo-bronquial principal permeable. Cambios post-quirúrgicos del segmento posterior del LSD, sin cambios. No se observan focos de condensación. Atelectasias subsegmentarias a nivel de lóbulo medio, língula y segmento basal lateral de LII. Pequeño nódulo benigno de forma triangular en segmento superior del LID, de 3.5 mm de diámetro, sin variaciones respecto a estudio previo. Superficies pleurales y pericardio sin alteraciones. Corazón de tamaño normal. Grandes vasos mediastínicos de trayecto y calibre normales. Nódulo pre-vascular de 15 mm de diametro mayor, sin cambios. Cambios post-quirúrgicos de la union esofago-gástrica sin variaciones. Esqueleto torácico sin lesiones de aspecto agresivo.

Impresión:
Cambios post-quirúrgicos en lóbulo pulmonar superior derecho. Nódulo mediastínico sin cambios.